Informe de TC de tórax

Hallazgos:
Se observan múltiples defectos de llene centrales bilaterales que comprometen el origen de las arterias pulmonares principales, con extensión hacia distal de ramas lobares e interlobares bilaterales. Se observan áreas de relleno alveolar de base pleural y vértice hacia el hilio, el mayor en el segmento superior del lóbulo inferior derecho y dos pequeñas en los segmentos posteriores de los lóbulos inferiores, sugerentes de infartos-hemorragia. Grandes vasos mediastínicos de calibre normal. El tronco de la arteria pulmonar mide 26 mm de diámetro. Desviación del septo interventricular, con relación VD/VI > 1, sugerente de signos de sobrecarga. Leve derrame pericáridico. No se observan linfonodos mediastínicos aumentados de tamaño. Superficies pleurales sin alteraciones. Árbol traqueo-bronquial principal permeable. Leve enfisema paraseptal de predominio apical. Fracturas antiguas del arco posterior de las novenas y décimo arcos costales izquierdos.

Impresión:
Tromboembolismo bilateral de aspecto agudo, con signos de sobrecarga. Áreas de relleno alveolar bilateral sugerentes de infartos-hemorragia pulmonar bilateral. Leve derrame pericárdico. Leve enfisema paraseptal.